TC de tórax
Descripción de hallazgos: Examen técnicamente adecuado, con buena opacificación de la arteria pulmonar. Defecto de llene central rodeado por contraste en rama arterial para el segmento medial del lóbulo medio, compatible con trombo agudo. Tronco de la arteria pulmonar de calibre normal, mide 24 mm. Cámaras cardíacas de tamaño conservado, con relación VD/VI menor a 1. Superficie pericárdica sin alteraciones. Moderado derrame pleural bilateral, con densidad de agua. Grandes vasos mediastínicos de trayecto y calibre conservados. No se observan adenopatías mediastínicas. Árbol traqueo-bronquial principal permeable. Pequeño traqueocele posterolateral inferior derecho. No se observa foco de condensación ni nódulos sospechosos. Atelectasias de los lóbulos inferiores. En el esqueleto torácico no se observa lesiones óseas destructivas. Sonda con extremo distal infradiafragmático
Impresión diagnóstica: Tromboembolismo pulmonar agudo, sin signos de sobrecarga ventricular. Moderado derrame pleural bilateral. Atelectasias de los lóbulos inferiores.